Tomografía computada de tórax

Hallazgos:
Árbol tráqueo-bronquial principal permeable. Dilatación del tronco de la arteria pulmonar, mide 31 mm. Grandes vasos mediastínicos de trayecto y calibre normal. Ateromatosis cálcica aorta torácica. Pulmones poco insuflados, con focos de condensación en ambos lóbulos inferiores. Opacidades parenquimatosas en ambos lóbulos superiores. Leve enfisema paraseptal y centrolobulillar con una bula de 2 cms en el lóbulo medio. Moderado a severo derrame pleural bilateral. No se observa linfonodos mediastínicos aumentados de tamaño. Corazón aumentado de tamaño.

Impresión diagnóstica:
Moderado a severo derrame pleural bilateral, asociado a focos de condensación en ambos lóbulos inferiores. Leve enfisema paraseptal y centrolobulillar. Cardiomegalia. Dilatación del tronco de la arteria pulmonar que puede estar en el contexto de hipertensión pulmonar. Ateromatosis cálcica aorta torácica.